TC de tórax

Descripción de hallazgos:
Arbol traqueobronquial principal de calibre conservado, permeable. Grandes vasos mediastínicos de trayecto y calibre normales. Pulmones adecuadamente insuflados, no se observan signos de condensación ni nódulos. No se observa derrame pleural ni neumotórax. Finas bandas atelectásicas subsegmentarias bibasales. Corazón de tamaño normal. No se observan adenopatías mediastínicas mayores a 10 mm. Como variante anatómica se observa un foramen esternal de 6 mm a nivel del tercio distal.

Impresión:
Examen sin hallazgos significativos.